Informe de TC de tórax

Hallazgos:
Árbol tráqueo-bronquial principal permeable. Pulmones bien insuflados, sin imágenes de condensación ni nódulos sospechosos. Pequeño nódulo de 3 mm en el LSI. Finas bandas atelectásicas basales bilaterales. Grandes vasos mediastínicos de trayecto normal. La aorta ascendente mide 46 mm y no presenta ateromatosis calcificada, el tronco de la arteria pulmonar 23 mm. Placas de ateroma calcificado en arteria coronaria derecha, válvula aórtica y aorta descendente. No se observa derrame pleural. No se observa linfonodos mediastínicos aumentados de tamaño. Corazón de tamaño normal. Esqueleto óseo sin evidencia de lesiones destructivas ni infiltrativas. Nódulo tiroideo izquierdo de 6 mm. Hígado de contornos nodulares, prominencia del caudado que impresiona estar en el contexto de daño hepático crónico.

Impresión:
Dilatación de la aorta ascendente. Signos de valvulopatía aórtica. Ateromatosis de aorta descendente y arteria coronaria derecha.